Tomografía computada de tórax
Descripción de hallazgos: Vía aérea central permeable. No se observan focos de condensación ni nódulos sospechosos. Nódulos calcificados aislados benignos. Atelectasias en banda en língula y lóbulo medio sin cambios. Superficies pleurales sin alteraciones. Corazón de tamaño normal. Pericardio fino. Grandes vasos mediastínicos permeables y de calibre normal. Ateromatosis aórtica. No se observan linfonodos mediastínicos mayores de 10 mm. Tiroides de tamaño normal con pequeños nódulos hipodensos bilaterales de hasta 5 mm. No se observa lesiones óseas de aspecto agresivo.
Impresión diagnóstica: Sin evidencia de diseminación torácica. Ateromatosis aórtica leve. Pequeños nódulos tiroideos.